Hallazgos:
Árbol traqueo bronquial permeable. No observo lesiones focales a nivel del parénquima pulmonar. Se observa como variante anatómica nacimiento de la arteria carótida común izquierda, a nivel de la arteria braquiocefálica. Grandes vasos mediastínicos de características conservadas. Cámaras cardíacas de amplitud normal. No se observan linfonodos mediastínicos ni hiliares aumentados de tamaño. No se observa derrame pleural ni neumoperitoneo.

Impresión diagnóstica:
Examen sin hallazgos patológicos.